TC de tórax
Hallazgos: Árbol traqueo-bronquial principal permeable. Persisten las alteraciones del parénquima pulmonar caracterizadas por presencia de retículo fino y bronquioloectasias por tracción de predominio subpleural en los lóbulos inferiores, con distribución homogénea, que se encuentran disminuidos de volumen y bronquiectasias y bronquiolectasias por tracción periféricas en los lóbulos superiores central. Algunos focos fibróticos peribroncovasculares en língula, lóbulo medio y lóbulo inferior derecho. Ha disminuido la presencia de vidrio esmerilado en la língula en los segmentos posteriores basales, actualmente corresponde a fibrosis. Persiste también leve enfisema paraseptal y algunos quistes pulmonares. Todos estos cambios no han variado significativamente respecto a estudio previo. No se identifican condensaciones ni nódulos sospechosos. Superficies pleurales y pericardio sin alteraciones. Corazón de tamaño normal. Calcificaciones coronarias y de la válvula aórtica. Grandes vasos mediastínicos de trayecto y calibre normales. Ateromatosis aórtica y de vasos supraaórticos. No se observa linfonodos mediastínicos aumentados de tamaño. Esqueleto torácico sin lesiones infiltrativas, acentuados cambios degenerativos glenohumerales. Secuela de fractura del sexto arco costal anterior izquierdo.
Impresión: Control de enfermedad pulmonar intersticial fibrosa no UIP, estable. Ateromatosis aórtica y coronaria.